Hallazgos:
Numerosos focos de condensación de distribución periférica, focos de atenuación en vidrio esmerilado, y bandas con discreta distorsión del parénquima pulmonar.Se observa compromiso de todos los lóbulos pulmonares. Tráquea y bronquios principales permeables. Estructuras vasculares mediastínicas de trayecto y calibre normales. Escasas placas calcificadas las paredes aórticas. Pequeña calcificación en el plano de la válvula aórtica. No se observa linfonodos mediastínicos aumentado de tamaño. Corazón de tamaño normal. Pericardio fino. No se observa derrame pleural.

Impresión diagnóstica:
Hallazgos compatible con neumonía multifocal, patrón típico COVID, con algunos signos sugerentes de organización.